Informe de TC de tórax
Hallazgos: Vía aérea central permeable. Parénquima pulmonar de volumen, y arquitectura conservados, trazas de enfisema. Corazón de tamaño normal. Modera ateromatosis parcialmente calcificada del arco aórtico. No observo adenopatías hiliares ni mediastínicas. La imagen de abdomen superior muestra signos de esteatosis hepática.
Impresión diagnóstica: Ateromatosis aórtica.